TOMOGRAFÍA COMPUTADA DE TÓRAX
HALLAZGOS: Tráquea y bronquios permeables, de calibre conservado. Parénquima pulmonar de estructura normal, sin focos de condensación. Pequeño quiste enfisematoso en el lóbulo superior derecho de 10 mm. Opacidades en vidrio esmerilado periféricas en el segmento lateral del lóbulo medio, inespecífica. No se observa derrame pleural. Grandes vasos del mediastino de trayecto y calibre conservado. Corazón de tamaño normal. Linfonodos hiliares y mediastínicos de tamaño normal. No se observan adenopatías cervicales o axilares.
IMPRESIÓN DIAGNÓSTICA: Densas opacidades en vidrio esmerilado en el lóbulo medio, inespecíficas, posiblemente inflamatorias.